Tomografía computada de tórax

ANTECEDENTES CLINICOS : Control Tu celulas germinales Pulmones de volumen conservado. Nodulo calcificado de 2 mm de diámetro en el segmento basal medial del lobulo inferior derecho, sin variación con respecto a tomografía previa. El árbol traqueo bronquial principal se observa permeable. No observo linfonodos mediastínicos aumentados de tamaño. Las estructuras vasculares mediastínicas no presentan alteraciones. Corazón de tamaño normal. No observo derrame pleural. No observo derrame pericárdico.

Impresión diagnóstica:
Pequeño granuloma calcificado en el lobulo inferior derecho.